Tomografía computada de tórax
Hallazgos: Tráquea y bronquios principales permeables, de calibre normal. Origen de la arteria carótida común en el tronco arterial braquiocefálico como variante normal. Dilatación del tronco de la arteria pulmonar (32 mm) y de las arterias pulmonares lobares, sin cambios significativos. Cambios fibróticos con bandas atelectásicas apicales y en segmentos mediales de ambos pulmones, que se correlacionan con el antecedente clínico de irradiación, sin variaciones. Patrón de opacidades lineales bilaterales subpleurales, de predominio basal, con leve retículo intralobulillar, y algunas bronquiolectasias por tracción, sin cambios significativos. No se observan adenopatías mediastínicas Calcificaciones parietales en la aorta torácica y segmentos proximales de tronco arterial braquiocefálico, carótida común y arteria subclavia izquierda. Corazón de tamaño normal. Placas calcificadas en arterias coronarias Derrame pericárdico laminar Tiroides levemente aumentada de tamaño.
Impresión diagnóstica: Cambios cicatrizales pulmonares apicales y mediales que impresionan en contexto de irradiación, sin cambios significativos. Signos de enfermedad intersticial con algunos elementos de fibrosis, también sin variaciones. Aumento de calibre del tronco de la arteria pulmonar. Derrame pericárdico laminar. Ateromatosis de aorta torácica, arterias del arco aórtico y coronarias. Bocio leve.